Tomografía computada de tórax
Hallazgos: Tráquea y bronquios principales permeables. No se identifica condensación ni nódulos pulmonares sospechosos. Nódulo poligonal de 3 mm en el lóbulo medio. Superficies pleurales lisas. Corazón de tamaño normal. Pericardio sin alteraciones. Grandes vasos mediastínicos de calibre conservado, permeables. Tronco de la arteria pulmonar mide 24 mm. No se visualizan linfonodos mediastínicos aumentados de tamaño. Linfonodos paraaórticos derechos de hasta 6 mm. Barra de fijación y elementos de osteosíntesis en columna toracolumbar, asociado a cage intervertebrales.
Impresión: Examen sin hallazgos significativos.